TC de tórax

Hallazgos:
Árbol tráqueo-bronquial principal permeable. Grandes vasos mediastínicos de trayecto y calibre normal. Pulmones sin imágenes de condensación ni nódulos. Bandas atelectásicas basal izquierda. No se observa derrame pleural. No se observa linfonodos mediastínicos aumentados de tamaño. Corazón de tamaño normal. En ventana ósea no se aprecian lesiones traumáticas.

Impresión diagnóstica:
Examen sin evidencia de lesiones traumáticas intratorácicas.